Hallazgos:
Árbol traqueo-bronquial principal permeable. Nódulo de la pared traqueal sin cambios. No se observa focos de condensación. Escasos nódulos pulmonares bilaterales, algunos calcificados, sin cambios. No se observa nódulos mayores de 4 mm. Superficies pleurales y pericardio sin alteraciones. Corazón de tamaño normal. Grandes vasos mediastínicos de trayecto y calibre normales. No se observa linfonodos mediastínicos aumentados de tamaño. Esqueleto torácico sin lesiones traumáticas ni infiltrativas evidentes.

Impresión:
Examen sin evidencias de diseminación torácica.